Hallazgos: Árbol traqueo-bronquial principal permeable. No se identifican focos de condensación ni nódulos. Superficies pleurales y pericardio sin alteraciones. Corazón de tamaño normal. Grandes vasos mediastínicos de calibre y trayecto conservados. Placas de ateroma parcialmente calcificadas en arco aórtico y aorta descendente. No se identifican linfonodos mediastínicos aumentados de tamaño. Esqueleto torácico sin lesiones óseas destructivas ni traumáticas evidentes. resumen degenerativos de articulaciones costo vertebrales. Pequeña hernia hiatal por deslizamiento.
Impresión diagnóstica: No se demostró diseminación torácica.